INFORME DE TC DE TÓRAX

HALLAZGOS:
Árbol traqueo bronquial principal permeable. Sin imágenes de condensación. Crecimiento de la mayoría de los nódulos descritos previamente, por ejemplo, nódulo de 6 mm en ápice derecho (imagen 34) que previamente media 4 mm, nódulo de 6 mm en LID que previamente media 4 mm (imagen 117) y nódulo de 6 mm en LM que previamente medía 3 mm (imagen 101), junto con aparición de varios pequeños nódulos en ambos campos pulmonares. Se ha hecho evidente un nódulo de 6 mm en el segmento lateral del lóbulo medio (imagen 84). Atelectasias subsegmentarias en la língula, sin cambios Superficies pleurales y pericardio sin alteraciones. Corazón de tamaño normal. Grandes vasos mediastínicos de trayecto y calibre normales. Reservorio subcutáneo con extremo distal en vena cava superior. No se observan linfonodos mediastínicos ni hiliares aumentados de tamaño. Linfonodos retrocrural derecho e hiliar derecho de hasta 9 mm, sin cambios. Esqueleto torácico con leves cambios degenerativos. Sin lesiones óseas traumáticas ni destructivas.

IMPRESIÓN:
Nódulos pulmonares bilaterales que han aumentado de tamaño y número, compatibles con implantes secundarios. Resto del examen sin cambios significativos a consignar.